HALLAZGOS:
En la aorta ascendente proximal, presenta un flap de disección que se inicia en relación al origen de la coronaria derecha, sin comprometer la válvula aórtica ni el origen de la coronaria izquierda. El flap de disección se extiende hacia el arco aórtico, aorta descendente y aorta abdominal. La carótida común izquierda presenta un flap de disección en su origen con un trombo intramural en un trayecto de 17mm, que disminuye menos de un 50 % el lumen. El tronco braquiocefálico derecha y subclavia izquierda, se encuentran permeables, de calibre normal, sin alteraciones aparentes. El tronco celíaco, la arteria mesentérica superior, la arteria renal derecha y la arteria ilíaca común derecha se encuentran permeables, emergen del lumen verdadero, y la arteria renal izquierda, la arteria mesentérica inferior y la arteria ilíaca común izquierda, son permeables, presenta su origen en el lumen falso, sin imágenes de disección en ellas. La aorta ascendente se encuentra dilatada hasta 45mm, con un trombo parietal que mide 8mm de espesor, luego disminuye su calibre, midiendo 37mm en la aorta descendente torácica, y 30mm en la aorta abdominal infradifragmática. Tronco de la arteria pulmonar de 27 mm de diámetro. Corazón de tamaño normal. Linfonodos mediastínicos de tamaño normal. Superficies pleurales y pericardio sin alteraciones. Árbol traqueo-bronquial principal permeable. Pulmonnas opacidades reticulares y en vidrio esmerilado en zona de declive, que impresionan corresponder a áreas de hipoventilación, en este estudio Esqueleto torácico sin lesiones. No se observan formaciones aneurismáticas. Eje porto-espleno-mesentérico y venas hepáticas permeables. Vena cava inferior y venas iliacas comunes, iliacas internas e iliacas externas permeables, de calibre y trayecto normales. Hígado de forma, tamaño y densidad normales. 3lesiones hipovasculares en el segmento VI y VII de hasta 10mm, inespecíficas. Vía biliar de calibre normal. Vesícula biliar distendida, de pared fina, con contenido homogéneo. Páncreas, bazo, riñones y glándulas suprarrenales de forma y tamaño normales. No se observa nefrolitiasis, hidronefrosis ni colecciones perirrenales. Vejiga moderadamente distendida, de pared fina, con contenido homogéneo. Próstata de tamaño normal. Estómago moderadamente distendido. Intestino delgado y colon de disposición y calibre normales. Sin signos de isquemia. No se observa líquido libre peritoneal ni linfonodos retroperitoneales mayores a 10 mm. Bases pulmonares sin alteraciones.

IMPRESIÓN DIAGNÓSTICA:
Disección aórtica Stanford A, con extensión hacia carótida interna derecha, aorta descendente, aorta abdominal y arteria ilíaca izquierda, con aparente compromiso de la emergencia de la arteria coronaria derecha, con emergencia desde el lumen falso de la arteria renal izquierda y la arteria mesentérica inferior. Lesiones hipovasculares hepáticas derechas, inespecíficas.